TC de tórax
Hallazgos: Árbol tráqueo bronquial principal permeable. No se observa foco de condensación ni nódulos pulmonares sospechosos. Bandas atelectásicas bibasales. Superficies pleurales y pericardio sin alteraciones. Corazón aumentado de tamaño a expensas de crecimiento de aurículas. Calcificaciones coronarias. Grandes vasos mediastínicos de calibre y trayecto normales. No se observa linfonodos mediastínicos aumentados de tamaño. Esqueleto torácico sin lesiones líticas ni destructivas evidentes. Signos de tiroidectomía parcial izquierda. Hernia hiatal por deslizamiento.
Impresión: Ateromatosis coronaria. Hernia hiatal. Cardiomegalia.